TC de tórax

Hallazgos:
Examen técnicamente adecuado, con buena opacificación de la arteria pulmonar y sus ramas. Defecto de llene compatible con trombo de aspecto agudo en una rama subsegmentaria del segmento basal lateral izquierdo. Se acompaña de condensación del parénquima distal con imagen de vidrio esmerilado, que puede corresponder a un área infarto. No se identifican otros defectos de llene del árbol arterial pulmonar. Tronco de la arteria pulmonar de 26 mm de diámetro. Cámaras cardiacas de tamaño conservado, con relación VD/VI < 1. Grandes vasos mediastínicos sin alteraciones. Como variante anatómica se aprecia origen común de la AC común izquierda y el tronco braquiocefálico. Linfonodos subaórtico prominente, mide 10 mm. Superficies pleurales y pericardio sin alteraciones. Árbol traquebronquial principal permeable. Pulmones adecuadamente insuflados, sin imágenes de condensación ni nódulos. Esqueleto torácico sin lesiones.

Impresión:
Tromboembolismo pulmonar asociado a área de posible infarto pulmonar. No hay signos de sobrecarga ventricular derecha ni hipertensión pulmonar. Linfonodos subaórtico prominente.